TC DE TÓRAX

HALLAZGOS:
Árbol traqueo bronquial principal permeable. No observo nódulos pulmonares. No observo derrame pleural. Fractura costal consolidada de arco posterior a derecha. Aorta torácica elongada, tortuosa, calcificaciones en el cayado. La arteria pulmonar de calibre normal. Extensas calcificaciones de arterias coronarias. Corazón de tamaño normal. Mínimo derrame pericárdico de distribución anterior.

IMPRESIÓN DIAGNÓSTICA:
Ateromatosis aortocoronaria.